Tomografía computada de tórax
Hallazgos: Árbol tráqueo-bronquial principal permeable. Pulmones adecuadamente insuflados, sin imágenes de condensación ni nódulos sospechosos. Superficies pleurales y pericardio sin alteraciones. No se observa derrame pleural. Grandes vasos mediastínicos de trayecto y calibre normal. Corazón de tamaño normal. No se observa linfonodos mediastínicos ni hiliares aumentados de tamaño. No se observa lesiones óseas traumáticas ni destructivas. Imagen de aspecto quístico en el segmento IVa hepático, de 20 mm de diámetro. Disminución difusa de la densidad hepática.
Impresión: Esteatosis hepática difusa.